Informe de TC de tórax

Descripción de hallazgos:
Vía aérea principal permeable. Leve engrosamiento parietal bronquial bilateral. Cambios postquirúrgicos de una lobectomía superior izquierda con presencia de clips y suturas quirúrgicas en el hilio correspondiente. No se observan focos de condensación. Atelectasias subsegmentarias apical izquierda y bibasales. Leve engrosamiento septal basal izquierdo, de contorno liso y bien delimitado. Pequeño nódulo de 2 mm en el segmento anterior del lóbulo superior derecho con aspecto a impactación mucosa. Nódulo parcialmente osificado de 10 mm, en el segmento superior del lóbulo inferior derecho, de aspecto secuelar. Impactaciones mucosas calcificadas en el mismo lóbulo. No se identifica nódulos de aspecto sospechoso. Leve derrame pleural izquierdo, sin evidentes imágenes nodulares en su espesor. Corazón de tamaño normal. Mínimo derrame pericárdico. Grandes vasos del mediastino de calibre normal. Calcificaciones parietales aórticas. No se observan adenopatías mediastínicas. Esqueleto torácico sin lesiones destructivas. Fractura costal izquierda, parcialmente consolidada. Esteatosis hepática. Lesión de aspecto quístico hepática izquierda de 20 mm. Granulomas hepáticos calcificados. Clips de colecistectomía.

Impresión diagnóstica:
Leve engrosamiento intersticial (septal) basal izquierdo que se sugiere controlar. Leve derrame pleural izquierdo. Nódulo parcialmente osificado derecho, de aspecto secuelar. Mínimo derrame pericárdico.